Tomografía computada de tórax
Descripción de hallazgos: Vía aérea central permeable. Engrosamiento bronquial bilateral mayor en la regiones basales. Atelectasia completa del lóbulo medio con bronquiectasias en su espesor. Múltiples bronquiectasias cilíndricas y varicosas de predominio en lóbulos inferiores mayor a izquierda. Tenues opacidades en vidrio esmerilado lobulillares asociadas a algunos nodulillos centrolobulillares de predominio basal posterior derecho. Nódulos de 5 mm basal posterior derecho (imagen 220), y otro nódulo de 4 mm basal posterior izquierdo (imagen 225). Superficies pleurales y pericardio sin alteraciones. Silueta cardíaca de tamaño normal. Aorta y tronco de la arteria pulmonar de trayecto y calibre normales. No se observan linfonodos mediastínicos aumentados de tamaño. Posibles adenopatías hiliares bilaterales. Esqueleto torácico sin lesiones traumáticas ni infiltrativas evidentes.
Impresión: Signos inflamatorios bronquiales. Atelectasia completa del lóbulo medio y bronquiectasias. Bronquiectasias cilíndricas y varicosas de predominio en lóbulos inferiores, asociados a elementos inflamatorios de la vía aérea distal en la base derecha ((bronquiolitis infecciosa). Nódulos pulmonares de aspecto indeterminado. Pequeños nódulos pulmonares inespecíficos.